TC de tórax
Hallazgos: Se obtiene contraste adecuada de la arteria pulmonar, pero en rango diagnóstico. El tronco de la arteria pulmonar se observa discretamente dilatado (33 mm). La arteria coronaria izquierda nace desde el tronco de la arteria pulmonar. No se observa defectos de llene sugerentes de trombo. Aumento de tamaño global de cámaras cardiacas, con predominio de cámaras izquierdas. Reflujo de medio de contraste hacia vena cava inferior y venas suprahepaticas. Signos de edema del intersticio axial y periférico. Áreas de atenuación en vidrio esmerilado en ambos pulmones. Árbol tráqueo-bronquial principal permeable. No se observa derrame pleural. Linfonodos mediastínicos discretamente aumentados de tamaño.
Impresión: Origen anómalo de la arteria coronaria izquierda desde arteria pulmonar (ALCAPA) Dilatación del tronco de la arteria pulmonar, compatible con hipertensión pulmonar No se observa signos de tromboembolismo pulmonar. Signos de edema pulmonar por falla cardiaca izquierda. .